Descripción de hallazgos:
Tráquea y bronquios fuentes de trayecto y calibre conservado, permeables. No se identifican linfonodos mediastínicos ni hiliares mayores de 10 mm. Bronquiectasias quísticas en lobulo superior derecho y lobulo medio. La mayor, alcanza 4 cm de diámetro máximo en el segmento anterior del lóbulo superior derecho. En comparación con examen previo se observa ocupación parcial de ellas con contenido líquido. Opacidades centrolobulillares en “ árbol en brote” en el lóbulo medio y segmento posterior del lóbulo superior derecho. Enfisema de distribución centroacinar de predominio en los vértices pulmonares. No se observan focos de consolidación, nódulos ni masas. Tampoco se evidencia derrame pleural. Corazón levemente aumentado de tamaño, sin signos de derrame pericárdico. Estructuras vasculares mediastínicas de aspecto conservado, evidenciándose ateromatosis calcificada aorto-coronaria. Esófago en posición habitual, de calibre normal. Osteocondroma en la septima costilla derecha.